Tomografía computada de tórax

Hallazgos:
Se obtiene contraste adecuado de la arteria pulmonar y sus ramas. El tronco de la arteria pulmonar se observa de calibre dentro de rangos normales. No se observa defecto de llene en ramas principales. En la rama del segmento basal anterior del lóbulo inferior derecho se observa un pequeño defecto de llene central sospechoso de trombo. Importante derrame pleural bilateral mayor a derecha. Condensación practicamente global del lóbulo inferior derecho, posiblemente por atelectasia pasiva, secundario al derrame pleural de gran cuantía. El parénquima pulmonar del lobulo superior derecho adyacente al derrame también presenta imagen de condensación periférica sugerente de atelectasia pasiva. Foco de condensación en el segmento medial del lóbulo medio. Nódulo de 5 mm en el segmento lateral del lobulo medio. Importante aumento de tamaño del ventrículo izqueirdo. Se observa aumento de grosor del intersticio axial y septal, lo que puede traducir algún grado de congestión pulmonar.

Impresión:
Imagen sospechosa de tromboembolismo pulmonar segmentario. Derrame pleural bilateral. Cardiomegalia. Nodulo de naturaleza indeterminada en el lobulo medio.